Hallazgos: Árbol tráqueo-bronquial principal permeable. Grandes vasos mediastínicos de trayecto y calibre normal. Nódulo sólido de 3 mm en el segmento lateral del lóbulo medio (imagen 133). Nódulo solido de 3 mm en el segmento anterior del lóbulo superior izquierdo (imagen 73). Dichos nódulos no son visibles en examen anterior, sin embargo, la comparación es limitada pues los cortes mostrados en las placas no necesariamente coinciden. No se observa derrame pleural. No se observa linfonodos mediastínicos aumentados de tamaño. Corazón de tamaño normal. Colelitiasis.
Impresión: Nódulos pulmonares sólidos de naturaleza indeterminada. Colelitiasis.